ANTECEDENTES CLÍNICOS: Artritis reumatoidea. Enfermedad intersticial. Nódulos pulmonares.
HALLAZGOS: Bronquiectasias cilíndricas basales bilaterales sin cambios inflamatorios. No se observan focos de condensación. Persisten los nódulos pulmonares bilaterales descritos previamente de hasta 6 mm sin cambios de tamaño ni morfología. Persiste un escaso reticulado subpleural basal bilateral, no evolutivo. Superficies pleurales normales. Corazón y grandes vasos de tamaño normal. Aterosclerosis aórtica y coronaria. Linfonodos hiliares y mediastínicos normales.